Informe de TC de tórax
Hallazgos: Árbol traqueobronquial principal permeable. Atelectasia subsegmentaria del lóbulo inferior derecho. No han aparecido nuevos nódulos pulmonares sospechosos. No se identifican focos de condensación. Tenue enfisema centrolobulillar, sin cambios. No se observa derrame pleural ni pericárdico. Linfonodos hiliares izquierdos sin cambios. Corazón de tamaño normal. Grandes vasos mediastínicos de calibre y trayecto conservado. Ateromatosis aortocoronaria. Persisten las lesiones óseas en los cuerpos vertebrales, esternón, costal y diáfisis humeral izquierda, sin cambios. Fractura del séptimo arco costal derecho conocida, consolidada.
Impresión diagnóstica: Atelectasia subsegmentaria del lóbulo inferior derecho. Matástasis óseas sin cambios significativos.